Tomografía computada de tórax

Hallazgos:
Tronco de arteria pulmonar mide 30 mm, se aprecia permeable al igual que las ramas principales, e intrapulmonares, no hay evidencia de tromboembolismo. Corazón de tamaño conservado, sin dilatación del VD. Stents y calcificación acentuada en arterias coronarias. Adenopatías hiliares izquierdas, y mediastínicas paratraqueales, prevasculares y subcarinales no confluentes, miden hasta 15 mm. Ateromatosis cálcica de la aorta y los troncos supraaórticos. Vía aérea central permeable. Alteración difusa de arquitectura pulmonar caracterizada por bronquiectasias por tracción, panalización, opacidades reticulares finas y vidrio esmerilado, de leve mayor extensión con respecto a estudio previo. La lesión previamente descrita en lóbulo superior izquierdo ha aumentado significativamente de tamaño, actualmente corresponde a una imagen cavitaria de 7 cm aproximadamente, con paredes engrosadas y mamelonadas, con extensión transcisural al segmento superior del lóbulo inferior, su cavidad central es anfractuosa, y la lesión contacta ampliamente la pleura hacia posterolateral. Existe un leve engrosamiento pleural izquierdo, sin derrame. Superficie pleural derecha sin alteraciones, pericardio fino y sin derrame. En esqueleto torácico no observo lesiones destructivas.

Impresión diagnóstica:
Examen negativo para tromboembolismo pulmonar. Lesión pulmonar izquierda que ha aumentado significativamente de tamaño con respecto a exámenes previos, como principal diagnostico plantea neoplasia, no se puede descartar infección cronica cavitaria de baja virulencia tal como micobacteria. Leve engrosamiento pleural izquierdo. Ateromatosis aórtica. Enfermedad coronaria. Adenopatías hiliares y mediastínicas. Enfermedad pulmonar difusa fibrosante, con leve progresión.